Hallazgos:
Vía aérea principal permeable. No se observa focos de condensación ni nódulos sospechosos. Nódulos poligonales subpleurales de 3 mm con características de linfonodos intrapulmonares (imágenes 99 y 173). Superficies pleurales y pericardio sin alteraciones. Corazón de tamaño normal. Grandes vasos mediastínicos de trayecto y calibre normales. No se observan linfonodos mediastínicos aumentados de tamaño. Esqueleto torácico sin lesiones de aspecto agresivo. En porciones visibles del abdomen se observa masa centrada en cabeza y uncinado del páncreas conocida.

Impresión:
Sin evidencia de diseminación torácica.